Informe de TC de tórax
Hallazgos: Vía aérea principal permeable. No se observa focos de condensación. Nódulos (3) de hasta 5 mm en el segmento medial del lóbulo medio. Moderado enfisema parseptal y centrolobulillar, mayor en lóbulos superiores. No se observa derrame pleural ni pericárdico. Cámaras cardíacas de tamaño normal. No se observa linfonodos mediastínicos aumentados de tamaño. Pequeña hernia diafragmática posterior de contenido adiposo. Pequeña imagen hipodensa en el cuerpo vertebral T7 con aspecto de hemangioma.
Impresión: Pequeños nódulos en el lóbulo medio, de naturaleza inespecífica. Enfisema pulmonar.